Informe de TC de tórax
Hallazgos: Se obtiene contraste adecuado de la arteria pulmonar y sus ramas. Artefactos de movimiento comprometiendo la visión de las arterias segmentarias del lóbulo inferior derecho. En esas condiciones no se observa imágenes de trombo hasta ramas segmentarias. El tronco de la arteria pulmonar se observa de calibre normal. No se observa dilatación del ventrículo derecho. Derrame pleural izquierdo de gran cuantía con atelectasia global del lóbulo inferior izquierdo, posiblemente por fenómenos de atelectasia pasiva. Líquido libre intra peritoneal.
Impresión: Examen negativo para tromboembolismo pulmonar.